Informe de TC de tórax

Hallazgos:
Árbol traqueo-bronquial principal permeable. No se observa focos de condensación ni nódulos sospechosos. En segmento apicoposterior izquierdo se observa bronquiectasia por tracción y signos de disminución de volumen. Enfisema centrolobulillar y paraseptal moderado en ambos campos pulmonares mayor a derecha. Bandas atelectásicas bibasales. Leve retículo periférico de predominio basal, con escasas bronquiolectasias por tracción, sin panalización. No se observa derrame pleural ni pericárdico. Grandes vasos mediastínicos de trayecto normal. Placas parietales calcificadas aórticas y en coronaria izquierda. Adenopatía paratraqueal derecha inferior de 11 mm. Linfonodos calcificados hiliares izquierdos. Esqueleto torácico con signos de patología degenerativa. No se observa lesiones traumáticas ni destructivas. Leve aumento de tamaño de la glándula tiroides, especialmente el lóbulo derecho. Aumento de densidad de partes blandas en región paraesternal izquierda superior.

Impresión:
Enfisema pulmonar. Atelectasia cicatricial parcial del lóbulo superior izquierdo. Aumento de densidad de partes blandas paraesternal izquierda, que podría corresponder a foco de contusión. Ateromatosis aorto-coronaria. Adenopatía paratraqueal inferior derecha de aspecto inespecífico.